Tomografía computada de tórax

Hallazgos:
Árbol tráqueo-bronquial principal permeable. No se observa imágenes de condensación. Banda de aspecto atelectásico basal derecho. Pequeños nódulos pulmonares calcificados bilaterales, benignos. No se observa derrame pleural. Grandes vasos mediastínicos de trayecto y calibre normales. No se observa linfonodos mediastínicos aumentados de tamaño. Corazón de tamaño normal. Ateromatosis cálcica de arterias coronarias.

Impresión:
Examen sin hallazgos patológicos significativos.